TC de tórax
Descripción de hallazgos: Árbol tráqueo-bronquial principal permeable. Grandes vasos mediastínicos de trayecto y calibre normal. Compromiso pulmonar difuso periférico caracterizado por opacidad en vidrio esmerilado bilateral de predominio basal, con relativo respeto subpleural. Presencia de bronquiectasias por tracción y quistes subpleurales. No se demuestra áreas de panalización categóricas. No se observa cambios con respecto a control previo. No se observa derrame pleural. No se identifican linfonodos mediastínicos aumentados de tamaño. Dilatación esofágica leve. Corazón de tamaño normal. Placa calcificada en arteria coronaria izquierda.
Impresión: Enfermedad pulmonar difusa, el patrón es compatible con NSIP, estable.